Tomografía computada de tórax

Hallazgos:
Examen sin posibilidad de adquisición en prono, por condición clínica del paciente. Árbol traqueo-bronquial principal permeable. Leve dilatación bronquial de los lóbulos inferiores. Atelectasias subsegmentarias en los segmentos basales posteriores. No se observa imágenes de condensación ni nódulos pulmonares sospechosos. No se observa derrame pleural, ni pericárdico. Corazón de tamaño normal. Grandes vasos mediastínicos de trayecto y calibre conservados. Leve a moderada ateromatosis aortica y coronaria, con algunas placas parcialmente calcificadas. Stent en arteria coronaria descendente. Placa de ateroma compleja de morfología irregular y gruesa en aorta descendente distal. No se observan linfonodos mediastínicos mayores a 10 mm. Esqueleto torácico sin lesiones traumáticas ni infiltrativas. Glándula tiroides disminuida de tamaño, de aspecto heterogéneo Pequeña hernia hiatal por deslizamiento

Impresión:
Examen sin evidencia de diseminación torácica secundaria. Signos de tiroiditis crónica Ateromatosis aorto-coronaria